Descripción de hallazgos:
Árbol traqueobronquial principal permeable. Calcificaciones de las paredes bronquiales. Gruesas opacidades reticulares bilaterales de predominio periféricas, con algunas áreas respetadas, con gradiente apico-basal, asociada a bronquiectasias por tracción. Se identifican algunas áreas más confluentes, constituyendo opacidades en vidrio esmerilado de predominio peribroncovasculares. Sin panalización. No se observa nódulos de aspecto sospechosos. No se observa derrame pleural. Corazón de tamaño normal. No se observa derrame pericárdico. Grandes vasos mediastínicos de trayecto y calibre conservados. Ateromatosis parcialmente calcificada aortica, de mayor cuantía en arco y aorta descendente, como tambien en el origen de los vasos supraaórticos, sin determinar una estenosis significativa. Linfonodos mediastínicos aumentados levemente de tamaño, de hasta 9 mm a nivel paratraqueal inferior derecho. Dispositivos de marcapasos sobreproyectado en la superficie del músculo pectoral mayor izquierdo, con dos electrodos continuos, cuyos extremos distales se ubican aurícula y ventrículo derecho respectivamente. Esqueleto torácico sin lesiones traumáticas ni infiltrativas. Clips quirúrgicos en el lecho vesicular.

Impresión diagnóstica:
Enfermedad pulmonar intersticial, con patrón de UIP. Ateromatosis aórtica y de los vasos supraaórticos.